Hallazgos: Se logra adecuada opacificación de tronco de arteria pulmonar y ramas principales. No se observan defectos de llene sugerentes de trombos. Tronco de la arteria pulmonar de calibre normal, mide 25 mm. La relación del diámetro entre ventrículo derecho y ventrículo izquierdo es menor a 1. Se observan algunos focos de atenuación en vidrio esmerilado bilaterales mayor a derecha, de predominio periférico en lóbulo superior medio e inferior. No se observan focos de condensación. Linfonodos mediastínicos normales Corazón de tamaño normal. Grandes vasos mediastínicos de calibre conservado, permeables. No se observa derrame pleural ni neumotórax.
Impresión diagnóstica: Examen negativo para TEP. Focos de atenuación en vidrio esmerilado bilaterales, que podrían corresponder a focos inflamatorios-infecciosos.